TOMOGRAFÍA COMPUTADA DE TÓRAX
HALLAZGOS: Examen limitado por artefacto de movimiento e hipoinsuflación. Vía aérea principal permeable, con cánula traqueal a 45 mm de la carina. Discreto aumento de atenuación de las partes blandas adyacentes a la cánula de traqueostomía en mediastino superior. No se han agregado focos de condensación. Opacidades en vidrio esmerilado en el aspecto posterior de ambas bases pulmonares, posiblemente por hipoinsuflación. Se ha resuelto derrame pleural. No se observa neumotórax. Pericardio sin alteraciones. Grandes vasos mediastínicos de calibre y trayecto normales. Dos catéteres venosos centrales derechos con extremo distal en vena cava superior. Corazón de tamaño normal. No se visualizan linfonodos mediastínicos mayores de 10 mm de diámetro. Sonda enteral con extremo distal infradiafragmático. Fracturas costales anteriores izquierdas sin cambios.
IMPRESIÓN: No se han agregado focos de condensación. Se ha resuelto el derrame pleural izquierdo. Resto sin cambios significativos.